TC de tórax
Antecedentes: Pancreatitis crónica. Control. No se cuenta con exámenes previos.
Descripción de hallazgos: Árbol tráqueo bronquial principal permeable. No se observa focos de condensación. Pequeña atelectasia subsegmentaria lóbulo superior derecho. No se observan nódulos mayores de 4 mm. Corazón de tamaño normal. Grandes vasos mediastínicos de trayecto y calibre normales. No se observa derrame pericárdico. No se observa engrosamiento ni derrame pleural. No se observa linfonodos mediastínicos ni hiliares aumentados de tamaño. Esqueleto torácico sin lesiones óseas traumáticas ni destructivas.
Impresión diagnóstica: Tomografía computada de tórax, sin hallazgos de significado patológico.